Hallazgos: Árbol tráqueo-bronquial principal permeable. Bronquiectasias y bronquiolectasias quìsticas y cilíndricas bilaterales asociados a engrosamiento de la pared bronquial y extensas áreas en árbol en brote. Extensas áreas de disminución de la atenuación y vascularizaciòn del parénquima pulmonar. Atelectasias cicatriciales bibasales. En el segmento apicoposterior del LSI se identifica nódulo sólido, de 2,3 cm de diámetro, contornos espiculados, calcificaciones punteadas y excéntricas. Múltiples nódulos calcificados bilaterales de hasta 4 mm. No se observa derrame pleural ni neumotórax. Adenopatías mediastínicas, de hasta 15 mm en región hiliar izquierda. Arteria pulmonar de trayecto y calibre normal. Corazón de tamaño normal. Ectasia difusa de la aorta torácica, mide 4, 2 cm y 3, 3 cm de diámetro en aorta ascendente descendente respectivamente. Ateromatosis calcica aórtica y arterias coronarias. Hernia hiatal por deslizamiento. En los cortes superiores del abdomen se identifican múltiples quistes renales bilaterales.
Impresión: Extensa enfermedad de la vía aérea, caracterizada por bronquiectasias, áreas de patrón obliterativo y otras de bronquiolitis exudativa. Nódulo pulmonar izquierdo de aspecto sospechoso de neoplasia, se sugiere controlar evolución con TAC en 6 semanas Adenopatías mediastínicas Ectasia difusa de aorta torácica. Ateromatosis calcica aórtica y arterias coronarias. Dilatación aneurismática aorta ascendente y descendente. Hernia hiatal.